Informe de TC de tórax

Descripción de hallazgos:
Vía aérea principal permeable. Focos de condensación peribroncovasculares en el lóbulo superior derecho, asociado a leve dilatación bronquial. Opacidades en vidrio esmerilado también peribroncovasculares en el lóbulo superior izquierdo y lóbulo inferior derecho. Trazas de enfisema centroacinar. Derrame pleural laminar derecho con una burbuja de gas aislada residual en el espacio pleural a nivel del lóbulo superior. Leve derrame pleural izquierdo basal asociado a engrosamiento liso y realce de las hojas pleurales y a atelectasia del segmento basal posterior del lóbulo inferior de este lado. Grandes vasos mediastínicos permeables y de calibre normal. Linfonodos mediastínicos no mayores de 10 mm. Sin lesiones óseas de carácter agresivo.

Impresión diagnóstica:
Focos de condensación y vidrio esmerilado bilaterales, con mayor compromiso del lóbulo superior derecho, que pueden ser de origen inflamatorio - infeccioso. Leve derrame pleural izquierdo con características tomográficas que sugieren exudado. Derrame pleural laminar derecho.